HALLAZGOS:
Examen técnicamente adecuado, con buena opacificación de la arteria pulmonar y sus ramas. No se observan defectos de llene en el árbol arterial pulmonar compatibles con trombos. Tronco de la arteria pulmonar de 27 mm de diámetro. Cámaras cardiacas de tamaño conservado, con relación VD/VI < 1. Grandes vasos mediastínicos sin alteraciones. Linfonodo paraaórtico de 9 mm. Superficies pleurales y pericardio sin alteraciones. Bronquiectasias quísticas en el segmento posterior del lóbulo superior derecho y lóbulo superior y segmento basal posterior izquierdo. En el segmento basal posterior izquierdo se aprecian algunas bronquiectasias quísticas con nivel hidroaéreo, asociado a opacidades en árbol en brote. Patrón en mosaico, con vasos de menor calibre en regiones pulmonares hipodensas. Árbol traqueo-bronquial principal permeable. Pulmones hipoinsuflados insuflados. Nódulo sólido de 7 mm en el segmento anterior el lóbulo superior izquierdo, de aspecto residual. Dilatación de la vía biliar extrahepática, mide hasta 13 mm, no es identificable un factor obstructivo. Neumoperitoneo.

IMPRESIÓN:
Examen sin evidencias de tromboembolismo pulmonar. Bronquiectasias quísticas en el segmento posterior del lóbulo superior derecho y lóbulo superior y segmento basal posterior izquierdo, en este último segmento con signos de sobreinfección. Patrón de mosaico de perfusión, probablemente secundario a enfermedad de la vía aérea. Dilatación de la vía biliar extrahepática, sin un factor obstructivo evidente. Neumoperitoneo.